Descripción de hallazgos: Árbol tráqueo-bronquial principal permeable. Pulmones adecuadamente insuflados, sin imágenes de condensación ni nódulos de aspecto sospechoso. Pequeño foco de enfisema centrolobulillar en el segmento basal posterior del LII. Superficies pleurales y pericardio sin alteraciones. Corazón de tamaño normal. Grandes vasos mediastínicos de trayecto y calibre normales. Tronco de la arteria pulmonar de 26 mm de diámetro. No se observa linfonodos mediastínicos aumentados de tamaño. Se identifica un ascenso de parte del fondo gástrico a la cavidad torácica compatible con una hernia hiatal. Esqueleto torácico sin lesiones destructivas.
Impresión: Sin evidencia de diseminación secundaria en el tórax de primario conocido. Hernia hiatal.